Informe de TC de tórax
Descripción de hallazgos: La raíz aórtica de morfología tricúspide y aspecto normal. No observo alteraciones parietales de aorta ascendente ni arco aórtico, troncos supraaórticos de origen convencional, permeables. Persiste flap de disección grueso, que delimita una falsa luz completamente permeable, el rasgo se extiende desde el itsmo hasta el segmento abdominal infra renal. Los diámetros de la aorta son: Anillo: 23 mm. Senos: 29 mm. Unión seno tubular: 26 mm. Aorta ascendente tubular: 32 mm. Arco aórtico: 26 mm. Unión toracoabdominal: 30 mm. El diámetro máximo del segmento comprometido por disección se encuentra en la aorta descendente torácica proximal y es de 34 mm, lo que representa estabilidad con respecto a estudio previo. El tronco celíaco, arteria mesentérica superior, arteria renal derecha y mesentérica inferior se originan de la luz verdadera, la renal izquierda desde la falsa luz, no hay evidencia de disección en las principales ramas de la aorta, estas presentan buen flujo, y no se observan signos de mal perfusión visceral. No hay compresión significativa de la luz verdadera. Arterias coronarias de origen convencional, permeables en segmento proximales, presenta calcificaciones en ramas DA y circunfleja. Tráquea y bronquios principales permeables. Pulmones bien insuflados. Persisten nódulos pulmonares subcentimétricos, sin cambios.
Impresión: Control de disección aórtica tipo B crónica, que no muestra variación significativa respecto a estudio previo. Pequeños nódulos pulmonares indeterminados, estables. Ateromatosis coronaria.